Tomografía computada de tórax

Hallazgos:
El árbol traqueobronquial es de calibre y trayecto conservado. Vasos mediastínicos y supraaórticos de calibre y configuración habitual. Corazón de tamaño conservado. No se identifican linfonodos mediastínicos aumentados de tamaño. Campos pulmonares bien insuflados, sin evidencias de condensaciones ni masas en el espesor del parénquima. Pequeño nódulo calcificado de 3 mm de diámetro en el lobulo inferior derecho, de aspecto benigno. No observo signos de neumotórax ni derrame pleural. Indice de Haller de 1,7, un ángulo de inclinación hacia la izquierda de 13,4° y un índice de asimetría de 1,06.

Impresión diagnóstica:
Pectum carinatum con inclinación esternal.